Tomografía computada de tórax
Descripción de hallazgos: Control. No se cuenta con exámenes previos. Hallazgos. Vía aérea principal permeable. No se observa focos de condensación ni nódulos pulmonares de aspecto sospechoso. Tampoco derrame pleural. Grandes vasos mediastínicos permeables y de calibre normal. Corazón de tamaño normal, no se observa derrame pericárdico. Linfonodos mediastínicos de tamaño normal. Presencia de tejido tímico en mediastino anterior, posiblemente hiperplasia. En las partes blandas de la región cervical inferior izquierda, por detrás de la vena yugular interna y de la carótida común y extendiéndose hacia posterior contactando un cuerpo vertebral cervical, se observa una lesión con densidad de tejido adiposo, ovalada, con aparentemente fina cápsula y finos tabiques, sin alteraciones del tejido circundante, que desplaza levemente las estructuras vasculares adyacentes y el lóbulo tiroideo izquierdo. Sin lesiones óseas de carácter agresivo. Lesión con densidad de partes blandas del plano cutáneo en la región preesternal superior, con calcificaciones puntiformes, alcanza un espesor máximo de 9 mm y una longitud craneocaudal de aproximadamente 20 mm.
Impresión: Lesión de estirpe lipomatosa cervical inferior izquierda. Lesión cutánea preesternal superior, de naturaleza indeterminada.